Hallazgos:
Examen técnicamente adecuado, con buena opacificación de la arteria pulmonar y sus ramas. No se observan defectos de llene en el árbol arterial pulmonar compatibles con trombos. Tronco de la arteria pulmonar de 33 mm de diámetro. Relación VD/VI > 1. Grandes vasos mediastínicos sin alteraciones. No se observan linfonodos mediastínicos aumentados de tamaño. Calcificación de linfonodo subcarinal. Superficies pleurales y pericardio sin alteraciones. Árbol traquebronquial principal permeable. Condensaciones basales bilaterales, la mayor retrocardíaca izquierda, compatible con lo descrito en radiografía contemporánea. Esqueleto torácico sin lesiones.

Impresión:
Examen sin evidencias de tromboembolismo pulmonar. Aumento del diámetro del tronco de la arteria pulmonar y la relación VD/VI que puede estar en contexto de hipertensión pulmonar. Condensaciones pulmonares bibasales. Calcificación del linfonodo subcarinal.